TC de tórax
Hallazgos: Árbol traqueo-bronquial principal permeable. Secreciones en el lumen de la tráquea y bronquio fuente izquierdo. Leve engrosamiento difuso de las paredes bronquiales. No se observan imágenes de condensación. Micronódulos centrolobulillares mal definidos bilaterales con predominio en lóbulos superiores. Nódulos sólidos de 4 mm en el segmento superior lóbulo inferior derecho y subpleural en el segmento superior del lóbulo inferior izquierdo (imagen 163 y 173). Nódulo poligonal en la cisura mayor izquierda compatible con linfonodo (Imagen 142). Leve enfisema paraseptal en lóbulos superiores. Atelectasia subsegmentaria basal izquierda. Superficies pleurales y pericardio sin alteraciones. Corazón de tamaño normal. Calcificaciones en las paredes aorticas y coronarias. Grandes vasos mediastínicos de trayecto y calibre normales. No se observa linfonodos mediastínicos mayores de 10 mm. Esqueleto torácico sin lesiones traumáticas ni infiltrativas evidentes. Pequeña hernia hiatal por deslizamiento. Vesícula biliar escleroatrófica.
Impresión: Enfisema pulmonar leve y signos de bronquiolitis respiratoria asociada a tabaquismo. Pequeños nódulos pulmonares bilaterales de naturaleza indeterminada. Ateromatosis aortocoronaria.